TC de tórax

Hallazgos:
Se ha instalado un catéter tipo PICC line con extremo distal en el tercio distal de la vena subclavia izquierda. Examen técnicamente adecuado, con buena opacificación de la arteria pulmonar y sus ramas. No se observan defectos de llene en el árbol arterial por pulmonar compatible con trombos. Tronco de la arteria pulmonar de 26 mm de diámetro. Cámaras cardíacas de tamaño conservado, con relación VD/VI < 1. No se observa derrame pericárdico. Grandes vasos mediastínicos sin alteraciones. No se observan linfonodos mediastínicos aumentado de tamaño. Ha aparecido moderado neumomediastino. No se observa derrame pleural ni neumotórax. Árbol traqueobronquial principal permeable. Persisten las extensas opacidades en vidrio esmerilado de similar distribución, con aumento de su densidad y de las áreas de consolidación. También se identifica en estas áreas engrosamiento septal, dando un patrón en empedrado. Leve engrosamiento parietal del tercio inferior del esófago

Impresión:
Examen sin evidencia de tromboembolismo pulmonar. Moderado neumomediastino Aumento de densidad en la áreas de vidrio esmerilado y de los focos de condensación. Leve engrosamiento parietal del tercio inferior del esófago